HALLAZGOS: Árbol traqueo-bronquial principal permeable. Engrosamiento reticular subpleural bilateral asociado a bronquiectasias y bronquiolectasias de tracción, con leve gradiente ápico - basal y con compromiso peribroncovascular en el pulmón derecho, asociado a opacidades en vidrio esmerilado parcheadas predominantemente en los lóbulos inferiores. No se observa panalización ni focos de condensación, tampoco nódulos de morfología sospechosa. Placa pleural calcificada en la língula, asociada a atelectasia del parénquima adyacente. Pericardio sin alteraciones. Corazón tamaño conservado. Arteria pulmonar con diámetro de 31 mm. Resto de los grandes vasos mediastínicos de trayecto y calibre normales. Ateromatosis calcificada aórtico-coronaria. Algunos linfonodos mediastínicos levemente aumentados de tamaño hasta 13 mm a nivel paratraqueal inferior derecho. Pequeña hernia hiatal por deslizamiento. No se observa lesiones óseas destructivas. Hígado de parénquima heterogéneo, de bordes romos, con hipertrofia del lóbulo izquierdo, asociado a esplenomegalia y desarrollo de circulación colateral portosistémica. Aumento de densidad del tejido adiposo de la raíz del mesenterio.
IMPRESIÓN: Enfermedad pulmonar difusa con elementos de fibrosis, con patrón inconsistente con UIP. El vidrio esmerilado predominante en los lóbulos inferiores puede corresponder a proceso inflamatorio sobreagregado o a exacerbación. Adenopatías mediastínicas. Leve dilatación de la arteria pulmonar. Ateromatosis aortocoronaria. Placa pleural calcificada izquierda, inespecífica. Daño hepático crónico asociado hipertensión portal. Signos de paniculitis mesentérica.